ANTECEDENTES: Obs plasmocitoma.
HALLAZGOS: Tráquea y bronquios de calibre normal, permeables. Banda atelectásica subsegmentaria en lóbulo inferior derecho. Linfonodos intrapulmonares bilaterales y granulomas calcificados de 2 mm. No se identifican áreas de condensación ni nódulos mayores de 4 mm. Ssuperficies pleurales normales Corazón de tamaño normal. Arteria pulmonar de calibre conservado. Aorta de calibre normal, con placas de ateroma parcialmente calcificadas en el cayado. Troncos vasculares supraaórticos permeables. No se identifican adenopatías en el mediastino. Tiroides con pequeños nódulos hipodensos de hasta 4 mm a derecha. Pequeña lesión insuflante la séptima costilla izquierda aspecto no agresivo. Fractura del cuerpo vertebral de L1 con aumento de partes blandas asociado..
IMPRESIÓN: Fractura del cuerpo vertebral del L1.